Tomografía computada de tórax
Hallazgos: Árbol traqueo-bronquial principal permeable. Foco de condensación que compromete los segmentos basales lateral y posterior del lóbulo inferior izquierdo, con áreas parchadas en vidrio esmerilado que se extienden hacia los segmentos basales del mismo lóbulo. Opacidades en vidrio esmerilado en el segmento lateral del lóbulo medio y segmentos basales del lóbulo inferior derecho, asociado a bandas atelectásicas subsegmentarias, en ambos lóbulos inferiores, lóbulo medio y língula. Enfisema paraseptal y centrolobulillar, con conformación de bulas en el ápex derecho. Pequeños granulomas calcificados bilaterales. No se observa nódulos de carácter sospechoso. Leve derrame pleural izquierdo y derrame pleural marginal derecho. Pericardio sin alteraciones. Corazón de tamaño normal. Grandes vasos mediastínicos de calibre y trayecto normales. Linfonodos mediastino de hasta 9 mm en el grupo paraaórtico. No se observa linfonodos mediastínicos mayores de 10 mm. Esqueleto torácico sin lesiones traumáticas ni infiltrativas evidentes.
Impresión: Focos de condensación basales, mayor a izquierda. Plantea el diagnóstico diferencial entre un compromiso infeccioso y tromboembolismo pulmonar. Leve derrame pleural izquierdo. Enfisema pulmonar leve. No se sugiere considerar evaluación con Angiotac.